TC DE TÓRAX
DESCRIPCIÓN DE HALLAZGOS: Vía aérea principal permeable, algunas secreciones en el bronquio intermedio. Moderado neumotórax y derrame pleural laminar derechos. Fino tubo de drenaje con extremo distal en la porción anterior y basal del espacio pleural derecho. Derrame pleural laminar izquierdo. El compromiso pulmonar extenso bilateral no ha variado significativamente, salvo discreta disminución en lóbulo medio y lóbulo inferior derecho, corresponde a focos de condensación parcheados e imágenes reticulares que se asocian a dilatación bronquial y algunos signos de disminución de volumen del parénquima. La línea leve enfisema pulmonar paraseptal y centrolobulillar. Acentuada dilatación de la aorta ascendente, mide 50 mm. Densas calcificaciones en el plano valvular aórtico. Calcificaciones aórticas y en los troncos supraaórticos. Corazón de tamaño normal, mínima cantidad de líquido pericárdico. Calcificaciones en arterias coronarias. Linfonodos mediastínicos menores de 10 mm. Catéter central periférico derecho con extremo distal en vena cava superior. Sonda enteral avanzada a abdomen. Persisten los signos de daño hepático crónico e hipertensión portal, con extensa ascitis. Ginecomastia bilateral. Sin lesiones óseas de aspecto agresivo.
IMPRESIÓN DIAGNÓSTICA: Moderado hidroneumotórax derecho. Similar extensión del compromiso pulmonar bilateral, con algunos signos de organización. Derrame pleural laminar izquierdo. Aneurisma de aorta ascendente. Ateromatosis aórtica y coronaria. Enfisema pulmonar.